Antecedentes clínicos de miopatía inflamatoria. Hallazgos. Tráquea y bronquios de calibre normal, permeables. No se identifican lesiones nodulares pulmonares ni áreas de condensación. No hay evidencias de enfermedad pulmonar intersticial difusa. No se observa derrame pleural. Corazón de tamaño normal. Arteria pulmonar de calibre conservado. Aorta de calibre y trayecto normales. Troncos vasculares supraaórticos de calibres normales. No se identifican adenopatías en el mediastino. No se observan lesiones óseas destructivas.

Impresión:
Examen sin hallazgos de significado patológico.